TOMOGRAFÍA COMPUTADA DE TÓRAX
HALLAZGOS: Árbol tráqueo-bronquial principal permeable. No se observan focos de condensación ni nódulos pulmonares de aspecto sospechoso, mayores a 4 mm. Superficies pleurales y pericardio sin alteraciones. Corazón de tamaño normal. Grandes vasos mediastínicos de trayecto y calibre conservado. No se observan adenopatías mediastínicas. No se identifican lesiones óseas traumáticas ni destructivas. Espondilosis multisegmentaria dorsal.
IMPRESIÓN DIAGNÓSTICA: Examen sin evidencias de diseminación torácica.